TC de tórax

Descripción de hallazgos:
Arteria pulmonar permeable y de calibre normal. Se observa contenido hipodenso parcialmente oclusivo en la descendente derecha que se extiende a la rama del lóbulo medio, así como también ocluyendo la rama apical posterior, basal posterior y lateral izquierda. Corazón de tamaño normal. Derrame pleural derecho de moderada cuantía con atelectasia se segmentos basales Adenopatías pretraqueales de esta 16 mm Signos de daño hepático crónico

Impresión diagnóstica:
TEP con compromiso de la descendente derecha y ramas del lóbulo medio, apical posterior y basales posterior y lateral izquierdo. Derrame pleural derecho de moderada cuantía con atelectasia pasiva. Daño hepático crónico.